TC de tórax
Descripción de hallazgos: Vía aérea principal permeable. Engrosamiento de las paredes bronquiales. No se observa sin imágenes de condensación. Franca regresión de las opacidades centrolobulillares bilaterales descritas previamente. Bandas atelectásicas bibasales. Persisten los nódulos pulmonares bilaterales, identificando un discreto aumento de diámetro (promedio 2 mm) en algunos de los de mayor tamaño, en particular, el nódulo del segmento posterior del LSD mide actualmente 19 mm (antes 18mm, imagen 136). No se observa derrame pleural ni pericárdico. Corazón de tamaño normal. Grandes vasos mediastínicos de trayecto y calibre normal. No se observa linfonodos mediastínicos aumentados de tamaño. Leve mayor tamaño de la lesión neoplásica del arco anterior de la 2° costilla izquierda, mide actualmente 84 x 59 mm. Osteocondromas en escápula derecha y costales, sin cambios significativos. Lesiones focales de predominio esclerótico en cuerpos vertebrales dorsales y esternón, no presentan variaciones significativas. Se ha retirado el reservorio de quimioterapia de la región pectoral derecha.
Impresión: Leve aumento de tamaño de la masa neoplásica y de los nódulos pulmonares de mayor tamaño. Resto del estudio sin variaciones significativas.